TC DE TÓRAX

HALLAZGOS:
Vía aérea permeable. Al comparar con el estudio anterior ha disminuido levemente el vidrio esmerilado de predominio basal, y la dilatación bronquial basal es levemente mayor, lo que sugiere disminución del componente inflamatorio y una fibrosis establecida. No han aparecido focos de condensación o panal. El compromiso predomina en las bases y no se ha extendido a otras áreas de los pulmones. No se observan nódulos mayores 5 mm. Pleura normal. Aorta y arteria pulmonar de calibre conservado. Corazón de tamaño normal. Linfonodos hiliares y mediastínicos sin alteraciones. Esófago de grosor conservado. Estructura ósea sin lesiones destructivas o infiltrativas.

IMPRESIÓN:
Hallazgos compatibles con neumonía intersticial no específica, con signos de leve mayor fibrosis.